Tomografía computada de tórax
Hallazgos: Examen técnicamente adecuado, con buena opacificación de la arteria pulmonar y sus ramas. No se observan defectos de llene en el árbol arterial pulmonar compatibles con trombos. Tronco de la arteria pulmonar de 27 mm de diámetro. Cámaras cardiacas de tamaño conservado, con relación VD/VI < 1. Como variante anatómica la arteria carótida común izquierda se origina del tronco braquiocefálico y la arteria vertebral izquierda se origina directamente de la aorta. Resto de los grandes vasos mediastínicos sin alteraciones. No se observan linfonodos mediastínicos aumentados de tamaño. Superficies pleurales y pericardio sin alteraciones. Árbol traqueo-bronquial principal permeable. Pulmones de adecuada transparencia, sin imágenes de condensación. Nódulo calcificado de 3 mm en la língula. Finas bandas atelectásicas subsegmentarias en língula, lóbulo medio y en ambos lóbulos inferiores. Esqueleto torácico sin lesiones traumáticas ni infiltrativas evidentes. Hernia de la línea media supraumbical con contenido adiposo y de la pared anterior del estómago, no complicada. Imagen parcialmente visible de aspecto quístico, de 58 x 38 mm, lobulada, con septos con calcificaciones que impresiona estar en relación a la cola pancreática. Imagen quística en relación al polo superior del riñón izquierdo que puede corresponder a un quiste, parcialmente visible en este estudio.
Impresión: Examen sin evidencias de tromboembolismo pulmonar. Finas bandas atelectásicas bilaterales. Pequeño nódulo pulmonar izquierdo calcificado, probablemente benigno. Hernia de la línea media supraumbilical sin signos de complicación. Imagen quística parcialmente visible en relación a la cola del páncreas de naturaleza indeterminada. Pequeña imagen hipodensa renal izquierda parcialmente visible de aspecto quístico.